Informe de TC de tórax

Hallazgos:
Árbol traqueo-bronquial principal permeable, engrosamiento parietal bronquial difuso. Pulmones adecuadamente insuflados, sin imágenes de condensación ni nódulos sospechosos. No se identifica derrame pleural ni neumotórax. Corazón de tamaño normal, sin derrame pericárdico. Calcificaciones coronarias. Grandes vasos mediastínicos de trayecto y calibre normales. Ateromatosis parcialmente calcificada de la aorta y vasos supraaórticos. No se observan linfonodos mediastínicos ni axilares aumentados de tamaño. Esqueleto torácico sin lesiones infiltrativas evidentes. Fractura parcialmente consolidada de la 11ª costilla derecha.

Impresión diagnóstica:
Ateromatosis aórtica, supraaórtica y coronaria. Alteración de la vía aérea caracterizada por engrosamiento parietal.